Hallazgos:
Vía aérea principal permeable. Escasas secreciones traqueales altas. Cisura accesoria medial del LID como variante. No se observa focos de condensación ni nódulos sospechosos. Bandas atelectásicas bibasales. Superficies pleurales y pericardio sin alteraciones. Corazón de tamaño normal. Calcificaciones coronarias. Grandes vasos mediastínicos de trayecto y calibre conservado. Placas de ateromas calcificadas aórticas y de vasos supraaórticos. Reservorio de quimioterapia pectoral derecho con extremo distal del catéter en unión cavo atrial. No se observan linfonodos mediastínicos aumentados de tamaño. Pequeñas calcificaciones mamarias bilaterales, sin cambios. No se observa lesiones óseas de aspecto agresivo. Foco de enostosis en el séptimo arcocostal izquierdo sin cambios.

Impresión:
Sin evidencia de diseminación torácica.